Tomografía computada de tórax
Descripción de hallazgos: Tráquea y bronquios principales bifurcación de calibre normal, permeables. Engrosamiento intersticial periférico asociado a líneas septales . Granulomas calcificados de 3 mm en lóbulos superior izquierdo. Derrame pleural bilateral de 23 mm. Derrame intracisural derecho asociado. Calcificación pleural anterior derecha de 23 mm y en pleura diafragmática ipsilateral de 20mm. Corazón globalmente aumentado de tamaño. Múltiples calcificaciones valvulares aórticas. Dilatación de la raíz aórtica de 41 mm. Aorta ascendente de de calibre normal. Ateromatosis de cayado y aorta descendente. Vena cava superior y tronco vasculares supraaórticos permeables. No se han agregado adenopatías en mediastino ni axilares. Linfonodo calcificado hiliares izquierdas con Secuela de fractura costales bilaterales, mayor izquierda, consolidadas. Cambios degenerativos dorsolumbares. Osteopenia difusa. Nódulo solido de 7 mm en el lobulo inferior izquierdo (imagen 197).
Impresión: Hallazgos compatibles con fenómenos de edema pulmonar en evolución. Derrame pleural bilateral. Pequeño derrame loculado latero-basal derecho y calcificaciones pleurales compatible con enfermedad pleural por asbesto. Importante cardiomegalia. Esclerosis calcificada de los velos aórticos. Dilatación de la raíz aórtica asociado. Nódulo pulmonar solido de naturaleza indeterminada.